Tomografía computada de tórax
Descripción de hallazgos: Examen técnicamente adecuado, con buena opacificación de la arteria pulmonar y sus ramas. No se observa defectos de llene en el árbol arterial pulmonar compatibles con trombos. El tronco de la arteria pulmonar dilatado, mide 34 mm de diámetro. Cámaras cardiacas de tamaño conservado, con relación VD/VI < 1. Ateromatosis parcialmente calcificada de la aorta y vasos supraaórticos, con estenosis de aproximadamente un 70% en la subclavia izquierda proximal. El resto de los vasos mediastínicos de trayecto calibre habitual. Adenopatías paratraqueales derechas e hiliares bilaterales, de hasta 17 mm. Superficies pleurales y pericardio sin alteraciones. Árbol traqueo-bronquial principal permeable. Dilatación bronquial y bronquiolar cilíndrica bibasal. Enfisema centrilobular confluente y paraseptal substancial bilateral. Quistes pulmonares bilaterales de pared fina, mayores en las bases. Extenso vidrio esmerilado difuso bilateral, con compromiso de todos los lóbulos pulmonares, que se asocia a focos de condensación en los segmentos superior, basal posterior y basal medial del lóbulo inferior derecho y otras condensaciones pequeñas subpleurales en el lóbulo inferior izquierdo. Esqueleto torácico sin lesiones de aspecto agresivo. Secuelas de fracturas costales anteriores bilaterales, con algunas pseudoarticulaciones a derecha. Nódulo sólido suprarrenal izquierdo de 20 mm.
Impresión: Examen sin evidencia de tromboembolismo pulmonar. Extenso vidrio esmerilado difuso y pequeños focos de condensación, de probable etiología inflamatoria - infecciosa. Patrón indeterminado para Covid 19. Enfisema pulmonar. Adenopatías paratraqueales derechas e hiliares. Dilatación del tronco de la arteria pulmonar. Ateromatosis aórtica y de vasos supraaórticos, con estenosis significativa en arteria subclavia izquierda proximal. Nódulo suprarrenal izquierdo, de naturaleza indeterminada.